Informe de TC de tórax
Descripción de hallazgos: Vía aérea central principal permeable. No se identifican focos de condensación ni nódulos pulmonares de aspecto sospechoso. Finas densidades lineales subpleurales y tenue vidrio esmerilado bibasal, inespecíficas. Bandas de atelectásicas bilaterales. Corazón de tamaño normal. Calcificaciones en vasos coronarios y algunas en el plano del anillo mitral. Grandes vasos mediastínicos de calibre normal. Tronco de la arteria pulmonar de 28 mm. Placas parietales calcificadas en el arco aórtico y aorta descendente. Pericardio fino, sin derrame. No se observa derrame pleural. No identifico adenopatías mediastínicas. Esqueleto torácico sin lesiones agresivas evidentes. Vía venosa yugular derecha, con extremo distal en vena cava superior.
Impresión diagnóstica: Ateromatosis aortocoronaria.